Tomografía computada de tórax

Hallazgos:
Examen técnicamente adecuado, con buena opacificación de la arteria pulmonar y sus ramas. No se observan defectos de llene en el árbol arterial pulmonar compatibles con trombos. Tronco de la arteria pulmonar de 19 mm de diámetro. Cámaras cardiacas de tamaño conservado, con relación VD/VI < 1. Grandes vasos mediastínicos sin alteraciones. Placas de ateroma en el cayado aórtico, algunas de ellas calcificadas. No se observan linfonodos mediastínicos aumentados de tamaño. Superficies pleurales y pericardio sin alteraciones. Árbol traqueo-bronquial principal permeable. Atelectasias subsegmentarias bibasales, mayores a derechas. Nódulo calcificado de 4 mm en el segmento lateral del LM. Esqueleto torácico sin lesiones traumáticas ni infiltrativas evidentes. Incidentalmente se identifica leve cantidad de líquido peri hepático y en menor medida periesplénico.

Impresión:
Examen sin evidencias de tromboembolismo pulmonar. Nódulo calcificado benigno en el lóbulo medio. Leve ascitis.